TC de tórax

Hallazgos:
Árbol tráqueo-bronquial principal permeable. Grandes vasos mediastínicos de trayecto y calibre normal. Tronco de arteria pulmonar de calibre normal, mide 22 mm. Pulmones bien insuflados, sin imágenes de condensación. Persiste patrón reticular intralobulillar bilateral y bronquioloectasias por tracción, de predominio izquierdo, compatibles con fibrosis en los segmentos inferior y basales posteriores. Impresiona levemente más acentuado con respecto a examen previo. No se observa derrame pleural. Pericardio sin derrame. Linfonodos mediastínicos, hiliares, parietales y axilares normales. Corazón de tamaño normal.

Impresión diagnóstica:
Sin evidencias de recidiva de su enfermedad de base en el tórax. No se observan alteraciones del retorno venoso sistémico. Signos de enfermedad pulmonar intersticial difusa con leve progresión respecto a examen previo.